INFORME DE TC DE TÓRAX
DESCRIPCIÓN DE HALLAZGOS: Hipoinsuflación pulmonar y ascenso diafragmático. Tráquea y bronquios principales, permeables. Tubo endotraqueal en buena ubicación. Focos de condensación en segmento posterior del lóbulo superior derecho y peribroncovasculares en ambos lóbulos inferiores. Bandas atelectásicas bibasales. Engrosamiento septal liso bilateral y tenues densidades en vidrio esmerilado, más evidentes en lóbulos superiores, de aspecto congestivo. Leve derrame pleural bilateral. Corazón de tamaño normal. Algunas calcificaciones en el plano de la valvular aórtico y de vasos coronarios. Arteria pulmonar de calibre normal, mide 26mm. Aorta torácica de calibre normal, con placas de ateroma parcialmente calcificadas. Catéter venoso yugular izquierdo con extremo distal en vena cava superior. Catéter venoso yugular derecho con extremo distal en la unión cavo atrial. No se identifican adenopatías en mediastino. Adenopatías de hasta 12 mm cervicales bajas bilaterales, mayor a derecha y axilar derechas. Glándula tiroides con área focal hipodensa mal definida de 9 mm en el lóbulo izquierdo. Cambios de aspecto edematoso del plano muscular - aponeurótico en relación al pectoral mayor y de las partes blandas periarticulares anteriores del hombro izquierdo, con algunas burbujas de gas. No se identifican colecciones. También existe edema del tejido celular subcutáneo y engrosamiento del plano cutáneo adyacente. No se identifican lesiones óseas destructivas. Sonda esófagica, con extremo distal en infradiafragmático.
IMPRESIÓN: Focos de condensación multifocal. Signos de congestión pulmonar. Cambios de aspecto edematoso en relación al plano muscular aponeurótico en hemitórax anterior izquierdo, con leve enfisema, sin identificar colecciones. Adenopatías cervicales bajas bilaterales y axilares ipsilaterales de aspecto reactivo. Leve derrame pleural bilateral. Ateromatosis aortocoronaria.